Hallazgos: Árbol traqueobronquial principal permeable. No se observan focos de condensación pulmonares ni nódulos de aspecto sospechoso. Superficie pleural y pericardio sin alteraciones. Corazón de tamaño normal. Grandes vasos mediastínicos de trayecto calibre normal. No se identifican linfonodos mediastínicos mayores de 10 mm. No se observan lesiones óseas de aspecto agresivo.
Impresión diagnóstica: Examen sin hallazgos de significado patológico.